TOMOGRAFÍA COMPUTADA DE TÓRAX

HALLAZGOS:
Árbol traqueo bronquial principal permeable. Atelectasias basales bilaterales, mayor en las regiones posteriores de los lóbulos inferiores No se observan nódulos sospechosos. Corazón impresiona de tamaño normal. Leve cantidad de líquido pericárdico. Grandes vasos mediastínicos de trayecto conservado. Arteria pulmonar aumentada de calibre, mide 38 mm. Leve dilatación focal en el cayado aórtico con diámetro de 35 mm a este nivel. La aorta ascendente mide 36 mm y la descendente 27 mm. Placas calcificadas aórticas, coronarias y en troncos supraaórticos. No se observan linfonodos mediastínicos o biliares aumentados de tamaño. Esqueleto torácico sin lesiones óseas traumáticas ni destructivas. Pequeña hernia hiatal por deslizamiento.

IMPRESIÓN:
Atelectasias basales bilaterales. Dilatación del tronco de la arteria pulmonar. Leve derrame pericárdico. Aterosclerosis aórtica y coronaria. Leve dilatación en el cayado aórtico.